TC de tórax

Descripción de hallazgos:
Tráquea y bronquios fuentes permeables, con secreciones en el lumen de la tráquea, bronquios principales y segmentarios de los lóbulos inferiores. Tubo traqueal con extremo a 11 mm de la carina. Han aparecido múltiples focos de condensación bilaterales, de predominio periférico, destacando compromiso de la totalidad del lóbulo inferior izquierdo. No se observa neumotórax. Leve derrame pleural bilateral de menor cuantía que en examen previo. Aorta permeable y de calibre conservado. Tronco de la arteria pulmonar mide 31 mm. Defectos de llene centrales en ramas arteriales pulmonares segmentarias del lóbulo superior izquierdo y lóbulo inferior derecho, sugerente de trombos. Corazón levemente aumentado de tamaño, con crecimiento de la aurícula izquierda. Linfonodos axilares, cervicales inferiores y mediastínicos levemente aumentados de tamaño. Aumento de densidad del tejido adiposo mediastínico y subcutáneo a la pared torácica, compatible con edema. Lesiones focales hepáticas hipodensas, sin cambios. Moderada ascitis y edema periportal. Sonda enteral con extremo infradiafragmático. Catéter venoso yugulares derechos con extremo en vena cava superior y catéter de Swan Ganz con extremo en arteria interlobar derecha. Lesión lítica acentuada en arco costal derecho y masa de partes blandas de la pared torácica y significativo menor tamaño que en examen previo.

Impresión diagnóstica:
Hallazgos compatibles con neumonia focal. Leve a moderado derrame pleural bilateral. Hallazgos sugerentes de tromboembolismo pulmonar segmentario subsegmentario bilateral. Cardiomegalia leve y leve dilatación del tronco de la arteria pulmonar. Tubo traqueal en situación baja. Masa de partes blandas de la pared torácica de significativo menor tamaño que en estudio previo.